TOMOGRAFÍA COMPUTADA DE TÓRAX
DESCRIPCIÓN DE HALLAZGOS: Vía aérea principal permeable. Han aparecido numerosas opacidades centrolobulillares bilaterales, algunos de ellos con morfología de árbol en brote, que predominan en el segmento anterior del lóbulo superior derecho, lóbulo medio y en ambas bases pulmonares. Se asocian a pequeños focos de condensación en ambos lóbulos inferiores y lóbulo superior derecho. Leve engrosamiento difuso de la vía aérea pequeña. Bronquiectasias cilíndricas y varicosas en la língula, sin mayores cambios. Han aparecido bronquiectasias en los segmentos basales ambos lóbulos inferiores y lóbulo medio . Sin imágenes de derrame pleural. Grandes vasos mediastínicos de trayecto y calibre conservados. Placas de ateroma calcificados en el cayado aórtico y en la aorta torácica descendente. No se observan linfonodos mediastínicos aumentados de tamaño. Corazón de tamaño normal, no se identifica derrame pericárdico. Esqueleto torácico sin lesiones traumáticas ni infiltrativas evidentes.
IMPRESIÓN: Nódulos centrolobulillares en árbol en brote asociado a leve engrosamiento de la vía aérea pequeña y focos de condensación, compatible con bronquiolitis infecciosa. Bronquiectasias en la língula sin cambios y aparición de bronquiectasias bibasales. Ateromatosis aórtica.